Informe de TC de tórax

Hallazgos:
Árbol tráqueo-bronquial principal permeable. Grandes vasos mediastínicos de trayecto y calibre normal, con calcificaciones en el arco aórtico. Pulmones bien insuflados, sin imágenes de condensación ni nódulos. No se observa derrame pleural. No se observa linfonodos mediastínicos aumentados de tamaño. Linfonodo paracardiaco de 11 mm de diámetro mayor. Corazón de tamaño normal.

Impresión:
Adenopatía paracardiaca